TC de tórax

Hallazgos:
Examen técnicamente adecuado, con buena opacificación de la arteria pulmonar y sus ramas. No se observa defectos de llene en el árbol arterial pulmonar compatibles con trombos. Grandes vasos mediastínicos sin alteraciones. Tronco de la arteria pulmonar es de calibre normal, mide 23 mm de diámetro. Placas de ateroma parcialmente calcificadas aórticas y en troncos supraaórticos. Arterias subclavias permeables y de calibre normal. No se identifica signos de compresión de las arterias subclavias tras la elevación de las extremidades superiores. Cámaras cardiacas de tamaño conservado, con relación VD/VI < 1. Pericardio sin alteraciones. Árbol traqueo-bronquial principal permeable. Pulmones adecuadamente insuflados, sin imágenes de condensación. Nódulo pulmonar izquierdo de 2 mm en el segmento ápico posterior del lóbulo superior izquierdo (imagen 105). Nódulo pulmonar derecho de 3 mm en el segmento basal posterior del lóbulo inferior derecho (imagen 273). No se observa linfonodos mediastínicos aumentados de tamaño. No se observa derrame pleural. Esqueleto torácico sin lesiones traumáticas ni infiltrativas evidentes. Cambios degenerativos de la columna dorsal. Aumento de tamaño difuso del lóbulo tiroideo izquierdo a expensa de varios nódulos hipodensos, con extensión intratorácica, que determina desplazamiento de la tráquea superior hacia la derecha. Pequeño nódulo tiroideo derecho.

Impresión:
Pequeños nódulos pulmonares bilaterales de naturaleza indeterminada. Bocio y nódulos tiroideos, con extensión intratorácica, que se sugiere estudiar dirigidamente con ultrasonido. Ateromatosis aórtica.